TC de tórax

Hallazgos:
Raíz aórtica protésica con válvula tricúspide. Velos aórticos finos, con calcificación leve. Anillo: 30,1 x 28,3 mm (perímetro: 86 mm; área: 567 mm²). Calcificación severa de las paredes de la raíz aórtica. La distancia de la coronaria izquierda nativa desde el anillo es de 24 mm. La CD presenta oclusión del ostium , su distancia al plano del anillo es de 29 mm. - Senos de Valsalva: ancho: 45 x 45 x 41 mm. Altura 23mm. - Unión sino tubular: 27 mm. - Aorta tubular ascendente: 31 x 28 mm. - Aorta ascendente distal: 29 x 28 mm. - Cayado aórtico: 29 x 28 mm. - Istmo aórtico: 25 x 25 mm. - Aorta descendente proximal: 25 x 25 mm. - Aorta descendente supradiafragmática: 24 x 22 mm. Aorta de calibre uniforme, sin placas de ateroma ni estenosis significativa. No se identifican flap de disección ni hematomas murales. Tronco braquiocefálico permeables, de calibre normal. Origen independiente de la arteria carótida común izquierda en el arco aórtico. Arterias subclavia derecha con diámetro mínimo de 6 mm. Arteria subclavia izquierda con diámetro mínimo de 5 mm. Aorta abdominal con diámetro mínimo de 16 mm. Placa no calcificada suprarrenal, que no determina estenosis significativa. Arteria renal derecha única, sin placas de ateroma ni estenosis significativa. No se observa riñón izquierdo. Eje iliofemoral: Derecho: - Ilíaca común: Diámetro mínimo 11 mm - Ilíaca externa: Diámetro mínimo 8 mm - Femoral común derecha a nivel de cabeza femoral: Diámetro mínimo 8 mm Izquierdo: - Ilíaca común: Diámetro mínimo 10 mm - Femoral externa: Diámetro mínimo 8 mm - Femoral común izquierda a nivel de cabeza femoral: Diámetro mínimo de 8 mm. No hay calcificación significativa de los accesos ilio femorales. Tortuosidad a izquierda de leve y derecha moderada. Normal grosor de la pared del VI, el septo mide 12 mm en diástole. El diámetro ventricular izquierdo de 7,4 cm en diástole y de 5,1 cm en sístole, con fracción de eyección estimada conservada en límite inferior de la normalidad. Tracto de salida de amplitud normal. Aurícula izquierda de tamaño aumentado, de 31 cm². En parénquima pulmonar no se identifican focos de condensación. Atelectasia subsegmentaria izquierda. No hay evidencias de derrame pleural. Como hallazgo incidental se observa: - Quiste hepático calcificado derecho conocido. - Ausencia del riñón izquierdo. - Cicatrices renales derechas. - Aumento de tamaño prostático hasta 66 mm el eje transverso. - Hernias inguinales bilaterales indirectas con contenido adiposo, sin signos de complicación.

Impresión:
Raíz aórtica de paredes severamente calcificadas, Válvula aórtica con calcificación leve y morfología descrita. Ejes íleo femorales de amplitud suficiente. Dilatación de cavidades izquierdas.